TC de tórax
Descripción de hallazgos: Árbol traqueo-bronquial principal permeable. Pulmones adecuadamente insuflados, sin imágenes de condensación ni nódulos sospechosos. Trazas de enfisema. Bandas parenquimatosas de aspecto atelectásico en base de lóbulo inferior derecho. Superficies pleurales y pericardio sin alteraciones. Corazón de tamaño normal. Grandes vasos mediastínicos de trayecto y calibre normales. Cateter de inserción periférica derecho con extremo distal en vena cava superior. No se observan linfonodos mediastínicos aumentados de tamaño. Cambios degenerativos de columna dorsal.
Impresión: Examen sin hallazgos de significado patológico específico.